Hallazgos: Árbol traqueobronquial principal permeable. No se identifican focos de condensación ni nódulos de aspecto sospechoso. Superficie pleural y pericardio sin alteraciones. Corazón de tamaño normal. Grandes vasos mediastínicos de trayecto calibre normal. No se identifican linfonodos mediastínicos mayores de 10 mm. No se observan lesiones óseas de aspecto agresivo.
Impresión: Estudio sin hallazgos patológicos.